Hallazgos: Examen limitado por artefacto de movimiento, con buena opacificación de la arteria pulmonar y sus ramas. El territorio vascular es evaluable sólo hasta el nivel segmentario. No se observan evidentes defectos de llene en el árbol arterial pulmonar que sugieran trombos. Tronco de la arteria pulmonar de 29mm de diámetro. Cámaras cardiacas aumentadas de tamaño a expensas principalmente de los atrios, en particular el derecho, la relación VD/VI es < 1. Grandes vasos mediastínicos de calibre conservado. Placas ateromatosas calcificadas en aorta y arterias coronarias. Leve aumento de tamaño de linfonodos mediastínicos. Superficies pleurales y pericardio sin alteraciones. Árbol traqueo-bronquial principal permeable. Densidad de relleno alveolar en la bifurcación de los segmentos basales del lóbulo inferior derecho y opacidad en vidrio esmerilado, mal definida, en la periferia del segmento basal lateral ipsilateral. Esqueleto torácico sin lesiones de aspecto agresivo.
Impresión: Examen limitado por artefactos de movimiento. No se observan signos de tromboembolismo pulmonar hasta el nivel segmentario. Focos de condensación y opacidad en vidrio esmerilado basal derecho sugerente de compromiso inflamatorio-infeccioso. Cardiomegalia y signos de sobrecarga de cavidades derechas. Ateromatosis aorto-coronaria.